TOMOGRAFÍA COMPUTADA DE TÓRAX

HALLAZGOS:
Aorta torácica de trayecto y calibre conservado en todos sus segmentos. No se observa dilatación aneurismática ni flaps de disección. Arteria carótida común izquierda con origen en tronco braquiocefálico como variante anatómica. Medidas de la aorta: Segmento Medida (mm) Anillo valvular aórtico 28 x 24 Porción sinusal 36 x 34 x 33 Unión sino-tubular 32 x 30 Aorta ascendente proximal 34 x 34 Aorta ascendente distal 28 x 26 Arco aórtico transverso 30 x 29 Arco aórtico distal 30 x 29 Istmo 29 x 28 Aorta descendente 27 x 26 Aorta infradiafragmática 28 x 28 Aorta a la altura del tronco celíaco 26 x 24 Aorta a la altura de la arteria mesentérica superior 24 x 22 Aorta a la altura de las arterias renales 22 x 20 Aorta infrarrenal 19 x 19 Árbol traqueo-bronquial principal permeable. Leve dilatación bronquial cilíndrica hacia los lóbulos inferiores. No se observa focos de condensación. Atelectasia parcial de aspecto cicatricial del lóbulo superior izquierdo con leve desviación del mediastino al lado izquierdo. Nódulo pulmonar de 7,6 mm en segmento basal posterior del lóbulo inferior derecho (imagen 112). Patrón de atenuación en mosaico bilateral que sugiere cambios obstructivos de la vía aérea. Superficies pleurales y pericardio sin alteraciones. Corazón de tamaño aumentado a expensas de la aurícula izquierda. Dilatación aneurismática del septum interauricular que se proyecta hacia la aurícula derecha. Tronco de la arteria pulmonar mide 27 mm. Leve dilatación de arteria bronquial derecha. Linfonodos mediastínicos de tamaño normal. Esqueleto torácico sin lesiones traumáticas ni destructivas. Quiste hepático simple de 30 mm. Quistes simples corticales y parapiélicos renales izquierdos.

IMPRESIÓN:
Examen sin signos de dilatación aneurismática de la aorta torácica. Leve dilatación bronquial en los lóbulos inferiores y hallazgos sugerentes de obstrucción de la vía aérea distal. Atelectasia parcial cicatricial de lóbulo superior izquierdo. Nódulo pulmonar derecho de naturaleza indeterminada. Aneurisma del septo interauricular.